Informe de TC de tórax

Hallazgos:
Leve ascenso del hemidiafragma izquierdo. Tráquea y bronquios principales permeables y de calibre normal. No se observa focos de condensación ni nódulos pulmonares de morfología sospechosa. Tampoco derrame pleural. Grandes vasos mediastínicos permeables y de calibre normal. Mínimas calcificaciones parietales aórticas. Corazón de tamaño normal, no se observa derrame pericárdico. Linfonodos mediastínicos e hiliares normales. No se observa lesiones óseas de aspecto agresivo en el esqueleto torácico.

Impresión:
Sin hallazgos de significado patológico.